TC DE TÓRAX
HALLAZGOS: Árbol traqueo-bronquial principal permeable. Enfermedad pulmonar difusa fibrosante, caracterizada por opacidades reticulares bilaterales de predominio basal y subpleural, asociadas a bronquiectasias y bronquiolectasias por tracción y algunas opacidades en vidrio esmerilado, que no ha variado significativamente en extensión. No se observa panalización. Nódulo pulmonar solido de 14 x 11 mm en LSI (imagen 76), que aumentó significativamente de tamaño según informe de PET/CT (medía 9 x 7 mm) y que no estaba presente en 2016. Se observa además otros dos nódulos (imagen 73 y 97) de 6 y 3 mm en el mismo lóbulo. No se observa derrame pleural. Corazón de tamaño aumentado. Pericardio sin alteraciones. Grandes vasos mediastínicos de trayecto normal. Tronco de arteria pulmonar mide 33 mm. Ateromatosis calcificada de arco aórtico y origen de arteria subclavia izquierda. No se observan linfonodos mediastínicos aumentados de tamaño. Esqueleto torácico sin lesiones traumáticas ni infiltrativas evidentes. Nódulos tiroideos hipodensos bilaterales. Reservorio de quimioterapia con extremo distal en vena cava superior. Gastrostomía bien situada.
IMPRESIÓN: Nódulos pulmonares izquierdos compatibles con implantes secundarios. El más grande aumentó de tamaño respecto a informe previo. Enfermedad pulmonar difusa fibrosante, similar a estudios anteriores. Cardiomegalia. Dilatación de arteria pulmonar. Ateromatosis aortica. Nódulos tiroideos bilaterales.